Tomografía computada de tórax
Descripción de hallazgos: Aorta de arteria pulmonar de calibre normal. Corazón de tamaño conservado. Pleural y pericardio sin alteraciones. Tráquea, vía aérea central permeables, de calibres normales. Parénquima pulmonar de volumen, arquitectura conservados, presenta finas atelectasias subsegmentarias de la língula y lóbulos inferiores. No presenta foco de consolidación pulmonar parenquimatosa. En las imágenes de abdomen superior se observa disminución difusa de la densidad del hígado.
Impresión: Atelectasias bibasales. Esteatosis hepática.